TC de tórax
Hallazgos: Aorta y troncos supraaórticos de configuración y calibre normales, permeables. No se observa zonas de estenosis, engrosamientos parietales ni flap de disección. Arterias pulmonares de configuración y calibre normales hasta nivel subsegmentario. El tronco de la arteria pulmonar mide 19 mm. No se identifica linfonodos mediastínicos ni hiliares mayores de 10 mm. Corazón de tamaño normal. Vía aérea principal permeable. No se observa imágenes de condensación. No se identifica derrame pleural ni neumotórax. Múltiples imágenes hipodensas en el lumen vesicular compatibles con cálculos.
Impresión: AngioTC de aorta torácica sin hallazgos patológicos, en particular no hay signos de actividad inflamatoria actual de la pared vascular. Colelitiasis.